Hallazgos: Árbol traqueo-bronquial permeable. Opacidades en vidrio esmerilado nodulares, subpleurales e imágenes quísticas pulmonares bilaterales sin cambios significativos. El nódulo subsólido de mayor tamaño se ubica en el segmento basal posterior de LII, mide 9 mm, sin cambios. Persiste atelectasia subsegmentaria en la língula. Superficies pleurales y pericardio sin alteraciones. Corazón de tamaño normal. Grandes vasos mediastínicos de calibre y trayecto normales. Ateromatosis cálcica de la aorta y arterias coronarias. No se observan linfonodos aumentados de tamaño. Esqueleto torácico sin lesiones traumáticas ni destructivas. IMPESION: Examen sin cambios significativos respecto a estudio previo.